DESCRIPCIÓN DE HALLAZGOS:
Árbol traqueo-bronquial principal permeable, con engrosamiento bronquial para los segmentos del lóbulo inferior derecho. Resolución de la condensación cavitada basal medial del lóbulo inferior derecho, con algunas bandas pleuroparenquimatosas de aspecto cicatricial y resolución de los focos de condensación periféricos de los lóbulos superiores, en su lugar sólo se observa focos de opacidad en vidrio esmerilado y atelectasias subsegmentarias. No se observa nódulos de carácter sospechoso. Nódulo con aspecto de linfonodo intrapulmonar y basal lateral derecho. No han aparecido nuevos focos de condensación. Resolución del derrame pleural. Corazón de tamaño normal. Calcificaciones en arterias coronarias. Grandes vasos mediastínicos de calibre conservado. Ateromatosis calcificada en arco y aorta descendente. Adenopatía paracardíaca derecha de 10 mm (previo 12 mm), no se observa otras adenopatías mediastínicas. Pequeñas adenopatías retroperitoneales, también de menor tamaño. Nódulo mamario derecho con una pequeña calcificación en su espesor, de similares características que en examen previo. Nódulo hipodenso tiroideo izquierdo. Imagen densa de 9 mm en el tejido adiposo subcutáneo del epigastrio.

IMPRESIÓN:
Resolución total de la condensación cavitada del lóbulo inferior derecho y del derrame pleural. Disminución de tamaño de adenopatía paracardíaca derecha. Ateromatosis aortocoronaria.